TC de tórax
Hallazgos: Aorta torácica de calibre conservado, sin imágenes parietales espontáneamente hiperdensas ni flap de disección. Presenta placas de ateroma parcialmente calcificadas en aorta descendente. Las medidas de la raíz de la aorta en tres cámaras son (en mm): - Plano valvular: 20. - Región sinusal: 30. - Unión sinotubular: 23. - Aorta ascendente: 30. Tronco de la arteria pulmonar de calibre normal (25 mm). Corazón de tamaño normal. Linfonodos mediastínicos de tamaño en rangos normales. Tráquea y bronquios fuentes permeables. Bronquiectasias cilíndricas en lóbulo medio y língula, con pequeño tapones mucosos en bronquios subsegmentarios. Opacidades en vidrio esmerilado peribroncovasculares en lóbulo medio y língula y algunas áreas de relleno alveolar en la periferia del lóbulo medio. No se observa derrame pleural.
Impresión: Bronquiectasias cilindricas en lóbulo medio y língula con fenómenos de impactación mucosa. Pequeño foco de relleno alveolar periférico en lóbulo medio. Ateromatosis cálcica aórtica.